INFORME DE TC DE TÓRAX
HALLAZGOS: Árbol traqueo-bronquial principal permeable. Pulmones sin imágenes de condensación ni nódulos sospechosos. Retículo subpleural, con algunas bronquiolectasias por tracción, engrosamiento perilobulillar y tenues áreas de vidrio esmerilado, de predominio basal bilateral más similar a extensión que en examen previo. No se observa panalización. Superficies pleurales y pericardio sin alteraciones. Corazón de tamaño normal. Grandes vasos mediastínicos de trayecto y calibre normales. Placas de ateroma hipodensas parietales aórticas. No se observa linfonodos mediastínicos aumentados de tamaño. Esqueleto torácico sin lesiones traumáticas ni infiltrativas. Reservorio de quimioterapia en región pectoral derecha con extremo distal del catéter en vena cava superior. Nódulo tiroideo izquierdo de 19 mm, con áreas centrales hipodensas.
IMPRESIÓN: Examen sin evidencia de diseminación intratorácica de primario conocido. Enfermedad pulmonar intersticial difusa, con algunos elementos de fibrosis, estable. Ateromatosis aórtica. Nódulo tiroideo izquierdo.